Hallazgos:
Árbol tráqueo-bronquial principal permeable. Pulmones bien insuflados, sin imágenes de condensación. Se observa crecimiento de los nódulos pulmonares visualizados en examen previo. El nódulo polilobulado del segmento basal posterior del LII mide 20 mm (en examen previo medía 8 mm). El nódulo del segmento superior del LID mide 17 mm (en examen previo medía 9 mm) y presenta nódulos satélite, el mayor de 10 mm. Han aparecido múltiples nuevos nódulos pulmonares bilaterales, no visualizados en examen previo. No se observa derrame pleural. Corazón con crecimiento biauricular. No se observa derrame pericárdico. Grandes vasos mediastínicos de trayecto y calibre normales. Ateromatosis cálcica aórtica y coronaria. Linfonodos mediastínicos de tamaño conservado. Adenopatía paracardíaca derecha de 9 mm. Esqueleto torácico sin alteraciones significativas. Tiroides aumentado de tamaño, con nódulos parcialmente calcificados.

Impresión:
Múltiples nódulos pulmonares, con crecimiento y aparición de nuevos nódulos en relación a control previo, compatibles con implantes neoplásicos secundarios. Cardiomegalia. Ateromatosis cálcica aortica y coronaria. Bocio nodular.